Tomografía computada de tórax
Hallazgos: Artefacto de movimiento respiratorio e hipoinsuflación. Múltiples opacidades nodulares centrolobulillares bilaterales distribución peribronquial y focos de condensación bilateral, de estos últimos los más significativos en ambos ápices pulmonares, lóbulo medio y en el segmento basal anteromedial del lóbulo inferior izquierdo. Asocia engrosamiento bronquial difuso, imágenes impactación mucosa y bronquiectasias de mayor cuantía en lóbulos superiores, lóbulo medio y língula. Algunas calcificaciones en relación a la imagen de condensación del segmento medial del lóbulo medio. Grandes vasos mediastínicos de calibre en conservado. Tronco de la arteria pulmonar de 30 mm. Placas ateromatosas calcificadas aórticas y en vasos supraaórticos. Pericardio sin alteraciones. Leve derrame pleural bilateral algo mayor a izquierda. Bandas atelectásicas bibasales. Corazón aumentado de tamaño. Calcificaciones en vasos coronarios. Linfonodos paratraqueales superiores e inferiores bilaterales, subcarinales e hiliares bilaterales de hasta 13 mm. Linfonodos epipericárdicos de hasta 7 mm. Esqueleto torácico sin lesiones de aspecto infiltrativo ni destructivo evidentes. Hernia hiatal por deslizamiento. Aumento de tamaño de la glándula tiroides de predominio izquierdo.
Impresión: Focos de condensación bilaterales y signos de bronquiolitis infecciosa. Dado antecedentes considerar infección por micobacterias. Leve derrame pleural bilateral. Bocio. Ateromatosis aortocoronaria y de vasos supraaórticos. Hernia hiatal.